TC de tórax
Descripción de hallazgos: Tráquea y bronquios centrales permeables. Voluminosa hernia hiatal que contiene la mayor parte del estómago, con rotación de este “órgano axial”. Dicho saco herniario mide 13 cm. En el parénquima pulmonar, se observa un nódulo triangular de 4 mm en el lóbulo inferior derecho, y un nódulo mal delimitado de 4 mm en el segmento posterior del lóbulo superior derecho. No observo adenopatías mediastínicas. La aorta y la arteria pulmonar demuestran un calibre normal.
Impresión: Dos nódulos pulmonares. Gran hernia hiatal.